Tomografía computada de tórax

Descripción de hallazgos:
Árbol traqueo-bronquial principal permeable. Divertículo traqueal de 6 mm. lateralizado a derecha, como variante anatómica. Finas opacidades reticulares hacia el aspecto declive del campo pulmonar derecho, que impresionan en contexto de hipoventilación. Pequeña opacidad lineal periférica pleuro-pulmonar hacia el segmento medial del lóbulo medio, con mínimo engrosamiento septal y pleural a este nivel, de aspecto residual. Pequeño quiste de 4 mm, en el segmento medial del lóbulo medio. No se observan imágenes de condensación ni nódulos mayores a 4 mm. en el parénquima pulmonar. Restantes superficies pleurales y pericardio sin alteraciones. Corazón de tamaño normal. Grandes vasos mediastínicos de trayecto y calibre normales. No se observan linfonodos mediastínicos aumentados de tamaño. Esqueleto torácico sin lesiones traumáticas ni infiltrativas evidentes.

Impresión diagnóstica:
TC de tórax sin evidencia de complicación traumática. Pequeña opacidad periférica pleuropulmonar en lóbulo medio, de aspecto residual.